TC de tórax

Descripción de hallazgos:
Tráquea y bronquios de calibre normal. Focos de condensación mal definidos asociados a opacidades en vidrio esmerilado adyacente que comprometen los segmentos posterior del lóbulo superior derecho, segmento lateral lóbulo medio y el lóbulo inferior derecho, este último con mayor compromiso de los segmentos superior y basales lateral y posterior. En el espesor del los focos de condensación de mayor tamaño del lóbulo inferior derecho, se identifica la presencia de algunas imágenes aéreas que muestran nivel líquido en su interior, la de mayor tamaño en segmento basal posterior que mide 27 mm. También en el lóbulo medio se identifica la presencia de algunas opacidades de aspecto nodular y de distribución peribroncovascular y subpleural. Campo pulmonar izquierdo sin focos de condensación. Bandas atelectásicas basales izquierdas. Leve derrame pleural bilateral, mayor a derecha. No se observa neumotórax significativo. Aorta torácica de calibre y trayecto normales, sin evidencia de hematomas murales, flap de disección ni de aneurismas. Restantes grandes vasos mediastínicos de calibre y trayecto normales. Corazón de tamaño normal. Pericardio fino. No se identifican adenopatías mediastínicas. No se observan colecciones ni signos de neumomediastino. Tejido tímico en mediastino anterior. Fractura de arco posterior de la primera costilla derecha. Irregularidad en arco anterior de tercera costilla derecha que también puede corresponder a fractura.

Impresión:
Hallazgos descritos sugieren la presencia de focos de contusión pulmonar hemorrágica y neumatoceles en contexto postraumático reciente. Pequeñas opacidades nodulares pulmonares derechas, que pueden traducir sobreinfección agregada. Leve derrame pleural bilateral, mayor a derecha. Fracturada costal derecha de aspecto agudo.